Informe de TC de tórax
Hallazgos: Examen técnicamente adecuado, con buena opacificación de la arteria pulmonar y sus ramas. Se observan defectos de llene en los segmentos antero basal y posterobasal del lóbulo inferior derecho, compatibles con trombos. Tronco de la arteria pulmonar de20 mm de diámetro. Cámaras cardiacas de tamaño conservado, con relación VD/VI < 1. Grandes vasos mediastínicos sin alteraciones. No se observan linfonodos mediastínicos aumentados de tamaño. Superficies pleurales y pericardio sin alteraciones. Árbol traqueo-bronquial principal permeable. Traqueocele posterolateral derecho. Se observan dos opacidades de base pleural en el segmento anterobasal del LID, que pueden estar en el contexto de infartos pulmonares. Bandas atelectásicas bibasales. Esqueleto torácico sin lesiones traumáticas ni infiltrativas evidentes.
Impresión: Signos de tromboembolismo pulmonar segmentario, en los territorios antes descritos, sin signos de sobrecarga ventricular. Opacidades en el segmento anterobasal del LID, que pudiesen estar en el contexto de infartos pulmonares. Bandas atelectásicas bibasales.